INFORME DE TC DE TÓRAX

HALLAZGOS:
Examen con artefacto de movimiento respiratorio y adquisición en espiración. Árbol traqueo-bronquial principal permeable. Algunas bronquiolectasias periféricas en el segmento anterior del lóbulo superior izquierdo, lingular y en ambos lóbulos inferiores , asociadas a algunas bandas parenquimatosas. No se observa focos de condensación ni panalización. Nódulo sólido aplanado y cisural derecho de 11 mm, que puede corresponder a linfonodo. Nódulo sólido de 16 mm en el segmento lingular. No se observa derrame pleural. Corazón aumentado de tamaño, con discreto aumento de tamaño de las cavidades derechas. Moderado derrame pericárdico, con densidad líquido. El pericardio está engrosado y realza en forma difusa. Grandes vasos mediastínicos de trayecto conservado. Tortuosidad de la aorta descendente. Tronco de la arteria pulmonar mide 33 mm de diámetro transverso. Ateromatosis aórtica parcialmente calcificada. Linfonodos mediastínicos retrotraqueal, subcarinal y paraesofágico inferior izquierdo de hasta 13 mm. Esqueleto torácico sin lesiones traumáticas ni infiltrativas.

IMPRESIÓN:
Moderado derrame pericárdico y signos tomográficos de pericarditis. Pequeñas adenopatías mediastínicas. Signos de enfermedad pulmonar intersticial leve. Signos de hipertensión pulmonar. Ateromatosis aórtica. Nódulo pulmonar izquierdo de naturaleza indeterminada.